Descripción de hallazgos: Árbol traqueo-bronquial principal permeable. Persisten opacidades nodulares bilaterales con distribución aleatoria en ambos campos pulmonares, la mayoría de leve menor tamaño que en examen previo, algunos de ellos se han cavitado, por ejemplo el nódulo en el segmento anterior del LSI (imagen 105). Un nódulo peribroncovascular del segmento basal anterior del lóbulo inferior derecho ha aumentado de tamaño de 19 a 23 mm. Opacidades nodulares centrolobulillares en vidrio esmerilado en LSD y LM. Atelectasias subsegmentarias lineales bibasales. Mínimo enfisema paraseptal bilateral, sin cambios. Resolución del derrame pleural. Significativa disminución del engrosamiento septal y del vidrio esmerilado bilateral. Corazón de tamaño normal. Persiste moderado derrame pericárdico. Escasa ateromatosis cálcica aórtica y de troncos supraaórticos. Adenopatía subcarinal que mide 12 mm en su eje menor. Esqueleto torácico sin lesiones traumáticas ni destructivas. Catéter venoso yugular derecho con extremo distal insinuándose en la aurícula derecha. Pequeñas calcificaciones mamarias bilaterales.
Impresión: Hallazgos compatibles con aspergilosis pulmonar angioinvasiva, con leve regresión. Resolución del derrame pleural y disminución significativa de los signos de edema intersticial. Resto sin cambios significativos.